Informe de TC de tórax

Hallazgos:
Árbol traqueo bronquial principal permeable. Parénquima pulmonar de estructura normal, no se observan focos de condensación. Atelectasia basal izquierda. Pequeño nódulo pulmonar de 2 mm en segmento lateral de LM. Calcificaciones pleurales a izquierda, no se ve derrame. Grandes vasos mediastínicos sin alteraciones. Corazón de tamaño normal. Pericardio sin alteraciones. Linfonodos mediastínicos de tamaño normal.

Impresión diagnóstica:
No se demostró adenopatías toracicas. Pequeño nódulo pulmonar derecho indeterminado.